Descripción de hallazgos:
Árbol traqueo-bronquial principal permeable. No se observa focos de condensación. Nódulo pulmonar sólido de 2 mm, en el segmento anterior de lóbulo superior derecho (imagen 141). Nódulo de 2 mm que impresiona calcificado en el segmento lateral del lóbulo medio. No se observa derrame pleural. Corazón de tamaño normal. Pericardio sin alteraciones. Grandes vasos mediastínicos de trayecto y calibre conservados. No se observan adenopatías mediastínicas. Esqueleto torácico sin lesiones óseas destructivas.

Impresión:
Pequeño nódulo sólido pulmonar de naturaleza indeterminada.